Tomografía computada de tórax

Hallazgos:
Examen técnicamente adecuado, con buena opacificación de la arteria pulmonar y de sus ramas. No se identifican defectos de llene en el árbol arterial pulmonar sugerentes de trombos. Tronco de la arteria pulmonar de 22 mm de diámetro. Cámaras cardíacas de tamaño conservado, con relación VD - VI menor de 1. Aorta torácica de calibre normal, sin evidencia de disección, ni hematoma mural. Grandes vasos mediastínicos sin alteraciones. No se observan linfondos mediastínicos aumentados de tamaño. Superficies pleurales y pericardio sin alteraciones. No se observa derrame pleural. Árbol traqueo bronquial principal permeable. Opacidades en vidrio esmerilado parchadas bilaterales y simétricas de predominio en segmentos posteriores de los lóbulos inferiores. Esqueleto torácico con aumento difuso de su densidad, compatible con diagnóstico de referencia. Fracturas del 7º al 11º arcos costales bilaterales, de aspecto no reciente, algunas de ellas no consolidadas.

Impresión:
Examen negativo para tromboembolismo pulmonar y síndrome aórtico agudo. Opacidades en vidrio esmerilado pulmonares bilaterales, podrían ser de origen infeccioso. Fracturas costales.